Informe de TC de tórax

Hallazgos:
Se logra adecuada representación de la aorta en fase angiográfica. Se evidencia aorta de calibre normal, con normal emergencia de los troncos supraaórticos. No se observan elementos sugerentes de disección ni hematomas murales. Presencia de salientes de perfil después de la emergencia de la arteria subclavia izquierda, demostrando irregularidad del lumen, que se proyectan en la media de la arteria compatible con placas ulceradas. Se logra adecuado contraste a nivel de arteria pulmonar y ramas segmentarias. No se observan defectos de llene sugerentes de trombos. Arteria pulmonar a nivel de la bifurcación de calibre normal. Árbol tráqueo-bronquial principal permeable. Grandes vasos mediastínicos de trayecto y calibre normal. Pulmones bien insuflados, sin imágenes de condensación. Nódulo de 16 mm en língula superior Derrame pericárdico de moderada cuantía. Derrame pleural leve bilateral. No se observa linfonodos mediastínicos aumentados de tamaño, algunos calcificados a izquierda.

Impresión:
Placas ulceradas del arco aortico. Derrame pericárdico de moderada cuantía Derrame pleural bilateral. Nódulo calcificado izquierdo, de aspecto benigno.